HALLAZGOS:
Catéter de quimioterapia con su extremo distal en vena cava superior. Árbol tráqueo-bronquial principal permeable. Grandes vasos mediastínicos de trayecto y calibre normal. Pulmones bien insuflados, sin evidencias de condensación. Nódulo de 5 mm. en el segmento posterior del LSD, sin variación significativa con respecto a examen previo. Nódulo de 3 mm. en el segmento basal lateral del LID, sin cambios. No se observa derrame pleural. No se observa linfonodos mediastínicos aumentados de tamaño. Corazón de tamaño normal.

IMPRESIÓN:
Nódulos pulmonares derechos, de aspecto indeterminado, sin variación en comparación a examen previo.